Informe de TC de tórax
Hallazgos: Árbol traqueo-bronquial principal permeable, con algunas secreciones en los bronquios principales Pulmones sin imágenes de condensación. Escasas imágenes de enfisema. Signos de progresión de su enfermedad intersticial con aumento de las opacidades reticulares periféricas asociadas a algunas bronquiectasias por tracción y panalización, de leve predominio hacia los lóbulos inferiores. Atenuación en vidrio esmerilado de mayor predominio hacia las bases pulmonares. Leve aumento de la panalización, sin un claro gradiente apico-basal. Respeto relativo de los senos costofrénicos posteriores. No se observan signos de atrapamiento aéreo o micronódulos. Pequeño nódulo sólido de 3,5 mm en el segmento posterior del lóbulo inferior derecho (imagen 100) y otro en el segmento superior del lóbulo inferior derecho (142) sin cambios. Nódulo pericisural de 4 mm, (imagen 138), sin cambios. Nódulo sólido de 5 mm, en el segmento apicoposterior de lóbulo superior A izquierda otros pequeños nódulos pulmonares sin cambios respecto a examen previo. No han aparecido nuevos nódulos pulmonares. No se observa derrame pleural. Corazón de tamaño normal. Grandes vasos mediastínicos de trayecto y calibre normal. Ateromatosis cálcica de la arteria coronaria y aorta. Esqueleto torácico sin alteraciones evidentes
Impresión: Enfermedad intersticial difusa con signos de progresión al comparar con examen previo. En el patrón radiológico predominan los hallazgos de fibrosis con aparición de algunos focos de panal en este control, lo que hace suponer que corresponde a una UIP. Nódulos pulmonares de aspecto inespecífico, sin cambios.